Informe de TC de tórax
Hallazgos: Examen técnicamente adecuado, con buena opacificación de la arteria pulmonar y sus ramas. No se observan defectos de llene en el árbol arterial pulmonar compatibles con trombos. Tronco de la arteria pulmonar de 21 mm de diámetro. Cámaras cardiacas de tamaño conservado, con relación VD/VI < 1. Grandes vasos mediastínicos sin alteraciones. No se observan linfonodos mediastínicos aumentados de tamaño. Enfisema pulmonar paraseptal en los lóbulos superiores. No se observa imágenes de condensación. No se observa derrame pleural ni neumotórax. A nivel de ambos lóbulos inferiores se observa engrosamiento bilateral de las paredes bronquiales, con contenido que puede corresponder a secreciones.
Impresión: Examen sin evidencias de tromboembolismo pulmonar. Enfisema pulmonar paraseptal apical bilateral. Los hallazgos descritos a nivel de los lóbulos inferiores puede ser de origen inflamatorio- infeccioso.